Tomografía computada de tórax

Descripción de hallazgos:
Arbol traqueobronquial permeable. Bronquiectasias cilíndricas y quísticas multisegmentarias, de predominio en lóbulos superiores, con engrosamiento peribronquial, impactación mucoide escasa, y opacidades en árbol en brote, que en comparación con estudio previo se observa sin cambios. De acuerdo a la clasificación de Bhalla, presenta actualmente un score de 12. Opacidades en vidrio esmerilado con patrón en mosaico, principalmente en lóbulos inferiores. No se observa condensación. Nódulo calcificado de 3 mm de diámetro en el segmento ápico-posterior del lóbulo superior izquierdo. No se observa derrame pleural. Grandes vasos mediastínicos de calibre normal. Corazón de tamaño normal. Pericardio sin alteraciones. Linfonodos múltiples mediastínicos, paratraqueales, subcarinales en ventana aortopulmonar y paraesofágicos, sin cambios de características en relación a examen anterior.

Impresión:
Bronquiectasias bilaterales asociado a enfermedad de la vía aérea pequeña, sin cambios en relación al examen anterior.